Tomografía computada de tórax
Hallazgos: Árbol traqueo-bronquial principal permeable. Bronquiectasia en segmento apical del LSD. Banda atelectásica subsegmentaria en LID. Resolución de las opacidades en vidrio esmerilado de segmentos basales posteriores de ambos lóbulos inferiores. Nódulo sólido de 3 mm en segmento basal lateral del LII sin cambios (imagen 178). Superficies pleurales y pericardio sin alteraciones. Corazón de tamaño normal. Grandes vasos mediastínicos de trayecto y calibre conservado. Calcificación del ligamento arterioso. Como variante anatómica se identifica origen común de la carótida izquierda del tronco braquiocefálico. No se aprecian linfonodos mediastínicos aumentado de tamaño. No se identifican lesiones óseas traumáticas ni destructivas. Cambios degenerativos de la columna dorsal y lumbar.
Impresión diagnóstica: Resolución de las opacidades en vidrio esmerilado del estudio previo. Estabilidad del nódulo pulmonar conocido. Bronquiectasia focal del LSD.